TOMOGRAFÍA COMPUTADA DE TÓRAX

HALLAZGOS:
Válvula aórtica de velos finos no calcificados apertura sistólica normal. Los diámetros de la raíz aórtica (milímetro) son: Anillo 27 Senos 38 Unión seno tubular 30. Aorta ascendente tubular 35 Arco aórtico con ateromatosis leve no complicada, aorta descendente con un diámetro homogéneo de 24 mm. La secuencia de origen de los troncos supraaórticos en la convencional y se observan permeables. Arterias coronarias de origen convencional, con ateromatosis leve no obstructiva en segmento proximales visibles en este estudio. árbol traqueobronquial principal permeable. Parénquima pulmonar bien insuflado, sin imágenes de condensación ni nódulos sospechosos. Arteria pulmonar de calibre normal, con ramas principales permeables, no hay imágenes de tromboembolismo central.

IMPRESIÓN:
Examen negativo para síndrome aórtico agudo y tromboembolismo pulmonar. Leve ateromatosis aortocoronaria.